Tomografía computada de tórax
Antecedentes clínicos: Evaluación de riesgo coronario.
Descripción de hallazgos: La medición de calcio coronario es de 0 unidad Agatston (UA). Raíz aórtica y arteria pulmonar de calibre normal. Corazón de tamaño normal. Hernia hiatal. Parénquima pulmonar y sin focos de condensación ni nódulos mayores de 5 mm.